Tomografía computada de tórax
Hallazgos: Árbol traqueo-bronquial principal permeable. No se observan imágenes de condensación. Pequeños nódulos pulmonares sólidos bilaterales todos menores de 4 mm. A modo de ejemplo algunos de ubicación subpleural en segmentos superiores del lóbulo inferior derecho e izquierdo (imagen 171 e imagen 192 respectivamente), otros de hasta 3 mm en el segmento posterior del lóbulo superior izquierdo (imágenes 84 y 125) y en el segmento basal posterior del lóbulo inferior izquierdo (imágenes 219 y 221). Pequeño nódulo de 3 mm de morfología poligonal en segmento anterior del lóbulo superior derecho, con el aspecto de linfonodo intrapulmonar. Superficies pleurales y pericárdica sin alteraciones. Corazón de tamaño normal. Grandes vasos mediastínicos de trayecto y calibre normales. Placas ateromatosas hipodensas, algunas parcialmente calcificadas en aorta. Calcificaciones de vasos coronarios, más extensas en territorio izquierdo. No se observa linfonodos mediastínicos aumentados de tamaño. Esqueleto torácico sin lesiones destructivas ni infiltrativas evidentes. Hemangioma del cuerpo vertebral T4. Tiroides de tamaño normal, con algunos pequeños nódulos hipodensos de hasta 5 mm en el lóbulo derecho.
Impresión diagnóstica: Pequeños nódulos pulmonares bilaterales, de naturaleza indeterminada. Ateromatosis aortocoronaria. Nódulos tiroideos derechos.